Hallazgos:
Tubo endotraqueal a 5 cm de la carina, permeable. Via venosa central con extremo distal en auricula derecha. Sonda enteral avanzada a abdomen. Condensacion asociada a atelectasia de los segmentos posteriores de los lobulos superiores y de ambos lobulos inferiores. Se observa también condensación en segmento lateral del lobulo medio. No se observa engrosamiento peribronquial ni de septos interlobulillares. Leve derrame pleural bilateral, mayor a derecha Grandes vasos medistinicos de calibre normal. La arteria pulmonar mide 23 mm, la aorta ascendente 32 mm y la descendente 25 mm. Corazon de tamaño nornal. No se observa derrame pericardico. Estructura osea de aspecto conservado.

Impresión:
Focos bilaterales de condensacion, con atelectasia de segmentos posteriores. Leve derrame pleural bilateral.